TC de tórax

Hallazgos:
Árbol traqueobronquial principal permeable. Leve engrosamiento difuso de las paredes bronquiales, sin cambios significativos. Pequeñas bandas atelectásicas bibasales. Parénquima pulmonar sin imágenes de condensación. No se observan nódulos pulmonares de aspecto sospechoso mayores 3 mm. Nódulos calcificados izquierdos benignos y opacidad nodular de 3 mm en lóbulo inferior izquierdo (imagen 241) con aspecto de linfonodo intrapulmonar. Superficies pleurales y pericardio sin alteraciones. Corazón de tamaño normal. Grandes vasos mediastínicos de trayecto y calibre normales. Algunas placas calcificadas en aorta. No se observan linfonodos mediastínicos aumentados de tamaño. No se aprecian lesiones óseas traumáticas ni destructivas en esqueleto torácico. Cambios postquirúrgicos en unión gastroesofágica.

Impresión:
Engrosamiento de las paredes bronquiales, inespecífico, sin cambios. Ateromatosis de la aorta. Resto del estudio sin nuevos hallazgos.